TC de tórax

Hallazgos:
Árbol traqueo-bronquial principal permeable. No ha aparecido nódulos sospechosos. No se identifican focos de condensación. Persisten las atelectasias subsegmentarias mediales del lóbulo medio, lingulares inferiores y basal posterior izquierdo, sin cambios. No se identifica derrame pleural ni neumotórax. Corazón de tamaño normal. No se identifica derrame pericárdico. Tenues calcificaciones de la válvula mitral. Grandes vasos mediastínicos de trayecto y calibre normales. Mínima ateromatosis parcialmente calcificada en origen de la arteria subclavia izquierda. No se observan adenopatías mediastínicas. Esqueleto torácico sin lesiones óseas traumáticas ni destructivas.

Impresión:
Sin evidencia de diseminación torácica de primario conocido. Mínima ateromatosis de la arteria subclavia izquierda.